Informe de TC de tórax
Antecedentes: Dolor torácico. Obs fracturas costales.
Hallazgos: Vía aérea permeable. Bandas parenquimatosas residuales basales bilaterales. Parénquima sin focos de condensación ni nódulos mayores de es 5 mm. Superficies pleurales normales. Aorta de trayecto y calibre conservado. Aterosclerosis aórtica y coronaria. Cambios quirúrgicos de revascularización miocárdica. Arteria pulmonar de calibre conservado. Linfonodos hiliares y mediastínicos de tamaño normal. Hernia hiatal por deslizamiento. Suturas metálicas esternales. No se observan fracturas costales. En las partes blandas de la pared torácica no se observan colecciones ni procesos expansivos.
Impresión diagnóstica: Aterosclerosis aórtica y coronaria. Hernia hiatal.